Informe de TC de tórax
Descripción de hallazgos: Traquea permeable. Engrosamiento parietal difuso de la vía aérea. Opacidades reticulares y áreas en vidrio esmerilado peribroncovasculares bilaterales, asociadas a bronquiectasias-bronquioloectasias por tracción y patrón en mosaico de predominio bibasal. Escasa panalización. Leve enfisema centrolobulillar y paraseptal en lóbulos superiores. En el segmento apical del lóbulo superior derecho se identifica una opacidad nodular irregular, que mide 14 mm. En el segmento basal lateral del lóbulo inferior derecho se identifica un nódulo sólido de 4 mm., inespecífico. Atelectasia parcial del segmento medial del lóbulo medio y língula. Corazón aumentado de tamaño. Pericardio sin alteraciones. Placas de ateroma en aorta, ramas principales y arterias coronarias. Dilatación del tronco de la arteria pulmonar, mide 34 mm. Aorta torácica de calibre normal. Linfonodos paratraqueal superior e inferior derechos aumentados de tamaño, miden hasta 15 mm. Glándula tiroides aumentada difusamente de tamaño. Esternotomía con suturas de alambre indemnes. Pequeña hernia hiatal Vesícula con dos cálculos en su interior que miden hasta 32 mm.
Impresión: Hallazgos compatibles con enfermedad pulmonar intersticial fibrosa con patrón inconsistente con UIP. Leve enfisema pulmonar. Nódulos pulmonares de naturaleza indeterminada. Cardiomegalia. Aumento de calibre de la arteria pulmonar que puede estar en contexto de hipertensión. Ateroesclerosis aortocoronaria. Adenopatias mediastínicas, inespecíficas. Bocio tiroideo. Colelitiasis. Hernia hiatal.